Tomografía computada de tórax

Hallazgos:
Examen técnicamente adecuado, con buena opacificación de la arteria pulmonar y sus ramas. No se observa defectos de llene en el árbol arterial pulmonar principal compatibles con trombos. Sin embargo, se han hecho evidentes extensos focos de condensación peribroncovasculares centrales en el lóbulo superior derecho y en el lóbulo superior izquierdo, rodeados de vidrio esmerilado, masiformes, que se extienden a los hilios pulmonares, determinando significativa disminución de calibre de las estructuras bronquiales y vasculares, especialmente de las ramas lobares izquierdas y amputación de las ramas subsegmentarias apicales del lóbulo superior derecho. Otro foco más pequeño periférico subpleural en el segmento apical del lóbulo superior derecho. Tronco de la arteria pulmonar de 25 mm de diámetro. Cámaras cardiacas de tamaño conservado, con relación VD/VI < 1. Aorta torácica de calibre normal, permeable. Linfonodos cervicales inferiores izquierdos y mediastínicos prevasculares, paratraqueales inferiores, hiliares y axilares bilaterales levemente aumentados de tamaño hasta 11 mm. Leve aumento del derrame pleural bilateral. Persiste el derrame pericárdico, de similar cuantía que en estudio previo. El tejido con densidad partes blandas conocido en el mediastino anterior, presenta similares características que en el estudio previo, comprometiendo desde el manubrio esternal hasta el tejido adiposo epipericárdico. Árbol traqueo-bronquial principal permeable. Engrosamiento difuso leve de las paredes bronquiales, con algunos tapones mucosos de la vía aérea distal. La lesión insuflativa del quinto arco costal anterior izquierdo y la secuela de fractura del onceavo arco costal posterior izquierdo, mencionados en estudio previo, no presentan cambios. Catéter yugular derecho con extremo distal en vena cava superior. Sin cambios. El resto del estudio sin nuevos hallazgos de relevancia que consignar.

Impresión:
Sin evidencias de tromboembolismo pulmonar. Focos de condensación de lóbulos superiores, lo más probable en contexto inflamatorio infeccioso. Tejido con densidad partes blandas mediastínico anterior, posiblemente en contexto de enfermedad linfoproliferativa, sin cambios. Leve aumento del derrame pleural bilateral. Leve derrame pericárdico sin cambios. Resto del estudio sin cambios.